HALLAZGOS:
Árbol traqueo-bronquial principal permeable. No se observa imágenes de condensación. Pequeños nódulos de 4 mm en el segmento anterior del lóbulo superior derecho (imagen 117) y en el segmento lateral del lóbulo medio (imagen 163). Imágenes aisladas de enfisema pulmonar centrolobulillar. Superficies pleurales y pericardio sin alteraciones. Corazón de tamaño normal. Grandes vasos mediastínicos de trayecto y calibre normales. Calcificaciones en el cayado aórtico y aorta descendente. No se observa linfonodos mediastínicos aumentados de tamaño. Secuelas de fracturas de cuarto y quinto arcos costales a derecha y de quinto arco costal anterior izquierdo. Costilla cervical izquierda, como variante anatómica.

IMPRESIÓN DIAGNÓSTICA:
Pequeños nódulos pulmonares derechos de naturaleza indeterminada. Mínimo enfisema pulmonar. Ateromatosis aortica.